TC de tórax
Hallazgos: Árbol tráqueo-bronquial principal permeable. Algunas atelectasias subsegmentarias en los lóbulos inferiores medio y lingular. No se identifica imágenes de condensación. Se identifican al menos 3 nódulos menores de 3 mm en el segmento posterior del lóbulo inferior izquierdo. Falta de de representación de la vena yugular y subclavia izquierda en forma parcial, puede estar en el contexto de trombosis crónica, sin cambios. Reservorio de quimioterapia en hemitórax izquierdo, con extremo distal en vena cava superior. Resto de los vasos mediastínicos de trayecto y calibre normal. Cambios quirúrgicos en la aorta ascendente, sin cambios. No se identifican linfonodos mediastínicos aumentados de tamaño. Ha aparecido una imagen nodular densa en el hemitórax derecho de 5 mm, sin significado patológico actual. Prótesis mitral con algunas calcificaciones de las arterias coronarias. Algunos cambios postquirúrgicos en esófago distal. Tiroides aumentada de tamaño. Se identifica una lesión nodular hipodensa -en el lóbulo izquierdo, de 7 mm de diámetro mayor, vista en examen previo. No se identifica lesiones óseas traumáticas ni destructivas. Cifoescoliosis tóraco-lumbar biconvexa.
Impresión: Algunas nódulos pulmonares pequeños estables respecto del examen previo, de naturaleza indeterminada. Trombosis crónica de la vena yugular y subclavia izquierdas. Bocio nodular.